Informe de TC de tórax

Hallazgos:
Examen técnicamente adecuado, con buena opacificación de la arteria pulmonar y sus ramas. No se observa defectos de llenado sugerentes de trombos. Tronco de la arteria pulmonar mide 29 mm. Grandes vasos mediastínicos de calibre y trayecto normal. Placas de ateromas mixtas aórticas y en origen de troncos supraaórticos. Catéter venoso epicutáneo derecho con extremo distal en vena cava superior. Cardiomegalia global de predominio izquierdo, con adecuada relación VD/VI. Calcificaciones coronarias. Leve derrame pericárdico. Derrame pleural moderado izquierdo y leve derecho. Ha aparecido un quiste aéreo de 13 mm subpleural en receso costofrénico derecho. Adenopatías paratraqueales superiores e inferiores, prevasculares, subcarinales e hiliares de hasta 15 mm. Axilares bilaterales de hasta 17 mm y cervicales bajas de hasta 16 mm. Todas de similar tamaño. Vía aérea central permeable. Engrosamiento difuso de las paredes bronquiales. Leve enfisema paraseptal y centroacinar estable. Vidrio esmerilado difuso asociado a engrosamiento septal de predominio a derecha. Mayor extensión y número de las opacidades nodulares y otras parcheadas en vidrio esmerilado de predominio periférico, actualmente de mayor densidad y bilaterales, en mayor cuantía a derecha. Pequeños focos de condensación periféricos en LSD. Nódulo sólido de 7 mm en segmento anterior del LSD (imagen 165) sin cambios. Atelectasia parcial del LII y la língula, y subsegmetarias del LID, de similar magnitud. Severa hepatoesplenomegalia y calcificación en vesícula biliar sin variaciones. Aumento difuso de la densidad ósea. No se observa lesiones óseas de aspecto agresivo.

Impresión:
Sin evidencia de tromboembolismo pulmonar. Progresión en extensión y densidad de las opacidades nodulares en vidrio esmerilado, siendo actualmente bilaterales y algunas condensantes, sugerentes de neumonía multifocal en evolución. Vidrio esmerilado difuso y engrosamiento septal sugerentes de congestión intersticial o linfática. Osteoesclerosis difusa concordante con diagnóstico de mielofibrosis. Resto sin cambios significativos que consignar.